TC DE TÓRAX
DESCRIPCIÓN DE HALLAZGOS: Tráquea y bronquios fuentes permeables. Impactaciones mucosas en la vía aérea distal del lóbulo medio y língula. No se observa focos de condensación. Pequeño nódulo pulmonar de 4 mm en el segmento lateral del lóbulo medio, sin cambios. No han aparecido otros nódulos. Grandes vasos mediastínicos permeables y de calibre normal. Corazón de tamaño normal, no se observa derrame pericárdico. Reservorio de quimioterapia en región pectoral derecha, con extremo de catéter en vena cava superior. No se observaron adenopatías ni derrame pleural. Compromiso óseo esclerótico difuso, similar a estudio previo. No se observa fracturas de aspecto reciente.
IMPRESIÓN: Examen sin cambios significativos.